HALLAZGOS:
Tráquea y bronquios principales permeables. Extensa condensación en relación a numerosas imágenes quísticas de distintos tamaños que compromete gran parte el lóbulo superior derecho, extendiéndose hasta el tejido adiposo extrapleural, las cavidades están conectadas entre sí, presentan algunos niveles líquidos en su interior. En las áreas no condensadas del lóbulo superior derecho se observa también numerosas pequeñas imágenes quísticas aéreas de pared fina. Estas cavidades no impresionan comunicadas con bronquios segmentarios. Llama la atención pequeñas imágenes densas lineales periféricas en el espesor de la condensación, la mayor de 12 mm, que impresionan de origen vascular, ¿pequeños seudoaneurismas? No se observa nódulos pulmonares de carácter sospechoso ni derrame pleural. Tampoco neumotórax. Grandes vasos mediastínicos permeables. Leve dilatación de arterias bronquiales bilaterales. Corazón de tamaño normal, no se observa derrame pericárdico. No se identificaron adenopatías. Sin lesiones óseas de carácter agresivo.

IMPRESIÓN:
Extensa condensación cavitada del lóbulo superior derecho. En el diagnóstico diferencial considerar malformación congénita pulmonar y de vía aérea (MCPA) sobreinfectada.